TC de tórax

Hallazgos:
Arbol tráqueo bronquial permeable. No se observan imágenes de condensación y nódulos en el parénquima pulmonar. Pleura y pericardio sin alteraciones. Grandes vasos mediastínicos de calibre conservado. Linfonodos calcificados mediastínicos e hiliar derecho.

Impresión diagnóstica:
Linfonodos mediastínicos e hiliar derecho calcificados de aspecto inespecífico.